Informe de TC de tórax
Hallazgos: Se obtuvo adecuada opacificación de territorio de arteria pulmonar con la inyección de contraste endovenoso. No se encontró defecto de llene que sugieran presencia de trombo embolismo. No hay dilatación del ventrículo derecho. La aorta torácica es normal. Hay linfonodos en la región paratraqueal inferior y subcarinal pero que no supera los 10 mm. Escasas opacidades en árbol en brote en el lóbulo superior derecho. Se distribuyen en la región peri bronquial. Dos nódulos adyacentes entre sí de 4 mm cada uno en el segmento antero medial del lóbulo inferior derecho. No hay derrame pleural ni pericárdico. Adenopatía hiliar izquierda de 10 mm.
Impresión diagnóstica: Sin evidencias de tromboembolismo pulmonar actual. Foco de bronquiolitis del lóbulo superior y pequeños nódulos agrupados en el lóbulo inferior derecho, probablemente origen inflamatorio infeccioso, se sugiere controlar.